Hallazgos:
Tráquea y bronquios principales permeables y de calibre normal. Secreciones en el lumen traqueal. Nódulo de 6 mm en el segmento anteromedial del lóbulo inferior izquierdo. Nódulo de 5 mm en el segmento lateral del lóbulo inferior izquierdo. No se observan focos de condensación. Superficies pleurales normales. Grandes vasos de configuración y calibre conservado. La aorta ascendente mide 3.6 cm y la aorta descendente 2.7 cm, medido a nivel de la bifurcación de la arteria pulmonar. Ateromatosis aórtica. Corazón de tamaño normal. No se observan linfonodos hiliares o mediastínicos aumentados de tamaño. Glándulas suprarrenales normales.

Impresión:
Pequeños nódulos pulmonares en el lóbulo inferior izquierdo de aspecto tomográfico indeterminado. Ateromatosis aórtica.